TC de tórax

Hallazgos:
Árbol tráqueo-bronquial principal permeable. Grandes vasos mediastínicos de trayecto y calibre normal. Se corrobora la existencia de un derrame pleural loculado en la base del hemitórax derecho. Las hojas pleurales se observa engrosadas y realzan con el medio de contraste, lo que sugiere que este derrame esun exudado. Condensación periférica del lobulo inferior derecho, adyacente al derrame encapsulado. No se observa linfonodos mediastínicos aumentados de tamaño. Aumento de tamaño del ventrículo izquierdo, el que presenta además aumento de grosor de sus paredes.

Impresión diagnóstica:
Derrame pleural loculado en la base pulmonar derecha, con características de exudado. Condensación pulmonar del lobulo inferior derecho.